Descripción de hallazgos:
Aorta torácica de calibre y trayecto normales. No se observa imágenes parietales espontáneamente hiperdensas ni flap de disección. Troncos supraaórticos levemente elongados, con algunas placas de ateroma parietales parcialmente calcificadas. Tronco de arteria pulmonar de calibre normal. Corazón de tamaño conservado. No se observa derrame pericárdico. Linfonodos mediastínicos e hiliares de tamaño normal. Vía aérea principal permeable. No se observa imágenes de condensación. No se observa derrame pleural ni neumotórax. Pequeño nódulo calcificado tiroideo izquierdo.

Impresión:
Angiotac de aorta torácica sin hallazgos patológicos. Ateromatosis cálcica de troncos supraaórticos. Pequeño nódulo calcificado tiroideo izquierdo.